TC de tórax
Hallazgos: Se identifica varios nódulos pulmonares bilaterales de distintos tamaños (al menos 9), el mayor de aproximadamente 14 mm de diámetro en el segmento basal posterior del lóbulo inferior izquierdo. El árbol traqueo bronquial principal se observa permeable. No se observan linfonodos mediastínicos aumentados de tamaño. Cámaras cardíacas de tamaño normal. Calcificaciones en el plano de la válvula aórtica. Calcificaciones en arterias coronarias. Escasas placas calcificadas en las paredes de la aorta.
Impresión: Imágenes compatibles con metástasis pulmonares. Ateromatosis calcica aortica y coronaria.